Informe de TC de tórax
Descripción de hallazgos: Árbol tráqueo-bronquial principal de calibre normal y permeable. Pulmones bien insuflados, sin condensación ni nódulos. Derrame pleural bilateral, mayor a derecha. Aorta toráxica, troncos arteriales supra aorticos y arteria pulmonar de calibre normales y permeables. Corazón aumentado de tamaño, sin derrame pericardico. No se observa linfonodos mediastínicos mayores a 10 mm.
Impresión: Derrame pleural bilateral escaso a izquierda, leve moderado a derecha con condensacion subsegmentaria posiblemente atelectasica. Cardiomegalia.